TOMOGRAFÍA COMPUTADA DE TÓRAX

HALLAZGOS:
Adquisición en espiración. Examen con buena opacificación de la arteria pulmonar y sus ramas. No se observan defectos de llene en el árbol arterial pulmonar compatibles con trombos. Tronco de la arteria pulmonar de 21 mm de diámetro. Cámaras cardiacas de tamaño conservado, con relación VD/VI < 1. Grandes vasos mediastínicos sin alteraciones. No se observan linfonodos mediastínicos aumentados de tamaño. Superficies pleurales y pericardio sin alteraciones. Árbol traqueo-bronquial principal permeable. Traqueocele lateral derecho de 9 mm. Sin significado patológico. No se observan nódulos sospechosos. Bandas atelectásicas basales subsegmentarias y fenómenos hipoventilatorios en ambas bases. Esqueleto torácico sin lesiones traumáticas ni infiltrativas evidentes. Pequeño nódulo tiroídeo izquierdo de 4 mm.

IMPRESIÓN:
Examen sin evidencias de tromboembolismo pulmonar.